Informe de TC de tórax

Descripción de hallazgos:
Vía aérea principal permeable, con engrosamiento difuso de las paredes bronquiales. Secreciones traqueales. No se observa focos de condensación. Nódulos pulmonares sólidos de 7 mm en el segmento basal lateral del lóbulo inferior derecho (162), de 8 mm en el segmento anterior del lóbulo superior izquierdo (120) y de 6 mm en el segmento superior del lóbulo inferior izquierdo (157). Otros nodulillos bilaterales menores de 6 mm. Retículo y vidrio esmerilado pulmonar bilateral periférico, con leve predominio basal, sin panal ni bronquiectasias por tracción. No se observa derrame pleural. Grandes vasos mediastínicos de calibre normal. Calcificaciones parietales en aorta. Corazón de tamaño normal. No se observa derrame pericárdico. Linfonodos de tamaño normal. Sin lesiones óseas de aspecto agresivo. Hernia de la línea media supraumbilical con contenido adiposo y asa de colon transverso, por defecto parietal de aproximadamente 47 mm.

Impresión:
Enfermedad pulmonar difusa, con patrón indeterminado. Nódulos pulmonares de naturaleza indeterminada. Ateromatosis aórtica. Hernia de la línea media supraumbilical.